Tomografía computada de tórax

Hallazgos:
Traquea y bronquios permeables, de calibre conservado. Bronquio cardiaco ya evidenciado en exámenes previos. Ha aumentado el reticulado, la dilatación bronquial correspondiente a bronquiectasias y bronquiolectasias por tracción y las opacidades en vidrio esmerilado que se observaban en estudio previo. Cambios predominantes en ambos lóbulos inferiores. No se observan nódulos en LSI y LSD evidenciados en estudio previo. No se observa derrame pleural. Escaso enfisema pulmonar sin cambios significativos. Bandas atelectásicas de aspecto cicatricial, en ambos lóbulos superiores, sin cambios. Grandes vasos mediastínicos de calibre normales. Nacimiento bovino de arteria carótida común izquierda. La aorta ascendente mide 37mm y el tronco de la arteria pulmonar principal mide 32 mm. Superficies pleurales y pericardio sin alteraciones. Corazón de tamaño normal. No se observan linfonodos mediastínicos mayores a 10 mm. Esqueleto torácico sin lesiones destructivas.

Impresión diagnóstica:
Enfermedad pulmonar intersticial con patrón de posible UIP, hay progresión al comparar con estudio anterior. Nódulos pulmonares han desaparecido al comparar con estudio previo.